TC de tórax
Descripción de hallazgos: Árbol traqueo-bronquial principal permeable. No se observan focos de condensación ni nódulos pulmonares mayores de 4 mm. Atelectasias basales posteriores bilaterales. Derrame pleural laminar bilateral. Pericardio sin alteraciones. Corazón de tamaño normal. Grandes vasos mediastínicos de trayecto y calibre normales. Trombo lineal en la vena yugular derecha que se extiende al tronco braquiocefálico. No se observan linfonodos mediastínicos aumentados de tamaño. Nódulos tiroideos derechos de hasta 7 mm. Esqueleto torácico sin lesiones.
Impresión: Atelectasias basales posteriores bilaterales y derrame pleural laminar. Trombosis parcial de vena yugular y tronco braquiocefálico derecho.